Informe de TC de tórax
Hallazgos: Tráquea y bronquios principales permeables. Pulmones bien insuflados sin imágenes de condensación nódulos ni masas. Corazón y vasos del mediastino de calibre y trayecto normal, no hay adenopatías mediastínicas. No observo derrame pleural ni pericárdico. No se demostró lesiones óseas destructivas.
Impresión: Sin hallazgos de significado patológico.